Tomografía computada de tórax

Hallazgos:
Examen técnicamente adecuado, con buena opacificación de la arteria pulmonar y sus ramas. No se observan defectos de llene en el árbol arterial pulmonar compatibles con trombos. Tronco de la arteria pulmonar de 28 mm de diámetro. Corazón y globalmente aumentado de tamaño, con relación VD/VI < 1. Grandes vasos mediastínicos de calibre normal, con placas de ateromas calcificadas en la aorta, origen de los vasos supra-aórticos y en las arterias coronarias. Linfonodos paratraqueales inferiores bilaterales y subcarinales de hasta 11 mm, similares al estudio previo. Moderado derrame pleural derecho, de similar cuantía. Pericardio sin alteraciones. Árbol traqueo-bronquial principal permeable. No se observan imágenes de condensación ni nódulos de carácter sospechoso. Engrosamiento septal difuso y opacidades en vidrio esmerilado de predominio derecho. Bandas atelectásicas subsegmentarias en ambas bases, lóbulo medio y língula. Leve enfisema paraseptal de predominio derecho, sin cambios. Esqueleto torácico sin lesiones traumáticas ni infiltrativas evidentes.

Impresión:
Examen sin evidencias de tromboembolismo pulmonar. Moderado derrame pleural derecho, asociado a signos de edema pulmonar. Cardiomegalia global. Adenopatías mediastínicas paratraqueales inferiores subcarinales. Ateromatosis aortocoronaria. Leve enfisema pulmonar.